Tomografía computada de tórax

Descripción de hallazgos:
Árbol traqueobronquial principal permeable. Nódulos pulmonares bilaterales pequeños, sin cambios significativos desde 2011, el de mayor tamaño se ubica en língula y mide 6 mm. Se observa aumento del retículo periférico, mayor en las bases, con aisladas bronquiolectasias por tracción. No ha aparecido panal. Trazas de enfisema centrolobulillar. Superficies pleurales y pericardio sin alteraciones. Corazón de tamaño levemente aumentado tamaño a expensas del VD. Grandes vasos mediastínicos de calibre normal, permeable. Placas de ateroma calcificadas y no calcificadas aórticas. No se observa linfonodos mediastínicos ni hiliares aumentados de tamaño. No se identifica lesiones óseas de aspecto infiltrativo en esqueleto torácico. Pequeña hernia hiatal por deslizamiento. Calcificaciones mamarias izquierdas. Pequeñas imágenes hipodensas renales a izquierda y en el hígado, de aspecto quístico.

Impresión diagnóstica:
Nódulos pulmonares bilaterales, estables desde 2011, benignos. Enfermedad pulmonar difusa con patrón indeterminado, con leve progresión. Ateromatosis aórtica.